Descripción de hallazgos: Vía aérea principal permeable. Leve engrosamiento parietal bronquial difuso. Pequeño divertículo traqueal en el aspecto posterior derecho del tercio superior. No se identifican focos de condensación ni nódulos sospechosos. Tenues opacidades nodulares centrolobulillares en las regiones superiores. No se identifica derrame pleural ni neumotórax. Corazón de tamaño normal. No se identifica derrame pericárdico. Grandes vasos mediastínicos de trayecto y calibre normales. Placas de ateroma en la pared aórtica. No se observan linfonodos mediastínicos aumentados de tamaño. No se identifica lesiones óseas traumáticas ni destructivas. Acuñamiento de T10 a T12, asociado a discreto aumento de la cifosis dorsal, irregularidad de las plataformas y osteofitos anteriores. No se identifican lesiones óseas traumáticas ni destructivas. Nódulo suprarrenal izquierdo de 21 mm no caracterizable.
Impresión diagnóstica: Leve engrosamiento parietal bronquial difuso. Signos de bronquiolitis respiratoria. Aterosclerosis aórtica.